TC de tórax

Descripción de hallazgos:
Árbol traqueo-bronquial principal permeable. No se observa imágenes de condensación ni nódulos sospechosos. Granulomas calcificados bilaterales, inespecíficos. Superficies pleurales y pericardio sin alteraciones. Corazón de tamaño normal. Grandes vasos mediastínicos de trayecto y calibre normales. Ateromatosis cálcica del arco aórtico. No se observan linfonodos mediastínicos aumentados de tamaño. Esqueleto torácico sin lesiones traumáticas ni infiltrativas evidentes. Pequeña hernia hiatal por deslizamiento. Incidentalmente las imágenes a través del abdomen superior muestran una calcificación irregular en el área de proyección de la vesícula, múltiples divertículos de colon, y quiste renal izquierdo de aspecto simple.

Impresión diagnóstica:
Sin evidencia de diseminación torácica. Ateromatosis cálcica aortica. Hernia hiatal. Quiste renal simple izquierdo. Calcificación irregular en la región vesicular, a estudiar dirigidamente.